Informe de TC de tórax

Antecedentes:
Neoplasia renal operada. Control.

Descripción de hallazgos:
Tráquea y bronquios permeables. No se observan focos de condensación. Persisten los pequeños nódulos pulmonares descritos previamente sin variaciones. No han aparecido otros nódulos. No se observa derrame pleural. Aorta torácica y arteria pulmonar de calibre conservado. Corazón de tamaño normal. No se observan adenopatías hiliares o mediastínicas. Linfonodos cervicales inferiores y axilares normales. Estructura ósea sin lesiones destructivas o infiltrativas. Hernia hiatal.

Impresión diagnóstica:
Pequeño nódulo pulmonar sin cambios.